TOMOGRAFÍA COMPUTADA DE TÓRAX
DESCRIPCIÓN DE HALLAZGOS: Árbol traqueo-bronquial principal permeable. Persisten algunos focos de condensación, siendo más evidentes hacia la periferia de los lóbulos superiores y del LID. El foco de condensación de mayor tamaño del lóbulo medio ha disminuido de tamaño. Reexpansión parcial del lóbulo inferior derecho. Enfisema paraseptal substancial y centrilobular confluente se mantienen sin cambios. Disminución del moderado derrame pleural derecho, con presencia de niveles hidroaéreos y de lóculos, los de mayor tamaño ubicados hacia el aspecto basal posterior y paravertebral de la cavidad pleural Se ha retirado el drenaje pleural. Disminución del líquido pericárdico. Tronco de la arteria pulmonar de calibre normal. Placas ateromatosas calcificadas en el arco y aorta descendente. Adenopatías paratraqueales inferiores, prevasculares, paraaórticas e hiliares derechas, estas últimas de hasta 15mm. Algunas adenopatías pericardiofrénicas, sin cambios. Esqueleto torácico sin lesiones agresivas. Vía venosa yugular derecha con extremo distal en vena cava superior.
IMPRESIÓN: Persistencia de algunos focos de condensación bilaterales de predominio periférico, que han disminuido. Reexpansión parcial del lóbulo inferior derecho. El contenido líquido y aéreo pleural ha disminuido respecto al estudio previo, siendo actualmente de leve a moderado, aunque persisten numerosos lóculos y niveles hidroaéreos. Se ha retirado el drenaje pleural. Adenopatías mediastínicas e hiliares derechas, posiblemente reactivas. Resto del estudio sin cambios.